HALLAZGOS: Árbol tráqueo-bronquial principal permeable. No se observan imágenes de condensación ni nódulos pulmonares mayores de 4 mm. Banda atelectásica subsegmentaria lingular, sin cambios. No se observa derrame pleural. Corazón de tamaño normal. El derrame pericárdico descrito ha disminuido significativamente, actualmente solo se observa líquido laminar. Grandes vasos mediastínicos de trayecto y calibre conservado. Los linfonodos prevasculares, paraesofágicos y paracardiacos han disminuido de tamaño, todos son menores de 5 mm. No se observan linfonodos cervicales aumentados de tamaño. En el mediastino anterior persiste imagen nodular de baja densidad en contacto con la superficie pericárdica, sin cambios significativos. El nódulo descrito en la región pectoral derecha en el tejido subcutáneo ha disminuido de tamaño, actualmente mide 5 mm. Esqueleto torácico sin lesiones traumáticas ni infiltrativas evidentes. Reservorio de QMT subcutáneo en pared torácica superior derecha con su extremo distal en vena cava superior. Hernia diafragmática posterior derecha con contenido adiposo.
IMPRESIÓN: Resolución del derrame pleural derecho. Disminución de tamaño de los ganglios paracardíacos aumentados de tamaño, descritos previamente. Disminución significativa derrame pericárdico. Estudio sin hallazgos sugerentes de diseminación torácica. Lesión quística de mediastino anterior sin cambios.